TOMOGRAFÍA COMPUTADA DE TÓRAX

HALLAZGOS:
Neumotórax izquierdo de moderada cuantía. Densidades lineales en el espacio pleural izquierdo con aspecto de adherencias. Mediastino en línea media. Pequeño derrame pleural bilateral. Numerosos nódulos y masas pulmonares bilaterales compatibles con metástasis. La de mayor tamaño se ubica en el segmento superior del LID de 35 mm. Algunos presenta centro hipodenso, posiblemente por necrosis central. Pequeño engrosamiento pleural nodular de 10 mm en el tercio superior y posterior del hemitórax derecho. Grandes vasos mediastínicos de trayecto y calibre normales. No se observa linfonodos mediastínicos mayores de 10 mm en el eje menor. Corazón de tamaño normal. Pericardio fino.

IMPRESIÓN:
Neumotórax izquierdo de moderada cuantía. Nódulos y masas pulmonares bilaterales compatibles con metástasis. Derrame pleural bilateral de escasa cuantía.